TOMOGRAFÍA COMPUTADA DE TÓRAX

ANTECEDENTES CLINICOS. TVP extremidad superior izquierda. Obs TEP ALLAZGOS: Catéter venoso subclavio derecho con extremo distal a nivel de aurícula derecha. Se obtiene adecuado contraste de arteria pulmonar, la cual mide 30 mm a nivel del tronco, presentando defectos endoluminales a nivel de bifurcación de arteria pulmonar izquierda con compromiso de ramas segmentarias anteriores y ápico posteriores de lóbulo superior, prácticamente toda la rama para el lóbulo inferior izquierdo, además de compromiso de ramas segmentarias de lóbulo superior e inferior derecho. Cámaras cardíacas de adecuada amplitud con relación ventrículo derecho - ventrículo izquierdo menor a 1. Se evidencian imágenes de condensación pulmonar periféricas de base pleural e imágenes internas en vidrio esmerilado a nivel de segmento lateral del lóbulo medio, segmentos basales del lóbulo inferior derecho y segmento superior de lóbulo inferior izquierdo, que impresiona estar en contexto de hemorragia o infarto pulmonar. En el segmento anterior del lóbulo superior derecho se evidencia una imagen de condensación nodular de 12 mm de diámetro asociado a un vaso central, que pudiera corresponder a lesión nodular. Arbol traqueo bronquial principal permeable. Aorta torácica y sus ramas de calibre y trayecto conservado. No se evidecian adenopatías mediastínicas. Nódulo tiroídeo izquierdo de 9 mm de aspecto indeterminado. En forma incidental se evidencian múltiples lesiones hepáticas hipodensas en ambos lóbulos, la mayor localizada en el lóbulo derecho de 5.7 cm de diámetro mayor. También se evidencia una lesión de 4 cm a nivel de la cola pancreática cercana al hilio esplénico. La vesícula biliar presenta pequeñas imágenes hiperdensas compatibles con cálculos una de ellas impresiona estar localizada en el cístico.

IMPRESIÓN DIAGNÓSTICA:
Tromboembolismo pulmonar, de aspecto agudo asociado a áreas de hemorragia o infarto pulmonar y dilatación de tronco pulmonar en el contexto de hipertensión pulmonar. Lesión nodular en el lóbulo superior derecho de aspecto indeterminado. Leve derrame pleural bilateral. Lesiones focales hepáticas y a nivel de la cola pancreática de aspecto neoplásico que se sugiere estudiar dirigidamente con tomografía computada de abdomen y pelvis con contraste. Colelitiasis.